TC de tórax

Antecedentes:
Obs tromboembolismo pulmonar. Obs insuficiencia cardíaca derecha.

Descripción de hallazgos:
En el territorio vascular pulmonar no se observan defectos de llene que sugieran tromboembolismo. El tronco de arteria pulmonar de calibre normal, mide 24 mm. Corazón de tamaño normal. La relación VD - VI es menor de 1. Electrodos marcapasos en aurícula y VD. Prótesis valvular aórtica de aspecto tomográfico normal. Dilatación de aorta ascendente, similar a estudio preoperatorio. En el mediastino se observa líquido retroesternal alargada desde el manubrio esternal que alcanza hasta la base del corazón, con tenue captación del medio de contraste en la periferia en la región inferior. No se observa gas. Tráquea y bronquios permeables, de calibre conservado. Secreciones traqueales. No se observan focos de condensación ni nódulos sospechosos. Superficies pleurales normales, sin derrame. Signos de daño hepático crónico y líquido libre intraabdominal. Suturas metálicas esternales sin signos de dehiscencia.

Impresión:
Examen sin hallazgos sugerentes tromboembolismo pulmonar o sobrecarga ventricular derecha Cambios quirúrgicos mediastínicos y colección residual retroesternal.